TOMOGRAFÍA COMPUTADA DE TÓRAX

DESCRIPCIÓN DE HALLAZGOS:
Examen limitado por artefactos de movimiento respiratorio e hipoinsuflación del paciente. Vía aérea principal permeable. Leve derrame pleural bilateral asociado a hipoventilación en el aspecto basal posterior de ambos lóbulos inferiores. Nódulo de 4 mm en segmento anterior del LSD. Dos nodulos sólidos cisurales en cisura menor que miden menos de 3 mm, posibles linfonodos. Un nódulo sólido en el segmento apical del lóbulo superior derecho de 5 mm, de aspecto indeterminado. Linfonodos de hasta 9 mm paratraqueales inferiores bilaterales, retrocrurales derechos y paraaórticos, inespecíficos. Corazón aumentado de tamaño. Grandes vasos mediastínicos de trayecto y calibre normales. Ateromatosis cálcica de arterias aorta y sus ramas supraaórticas y coronarias. Cambios degenerativos de columna dorsal. Dispositivo marcapaso unicameral posicionado en el aspecto superior de la pared torácica izquierda, con electrodo posicionado en ápex cardíaco.

IMPRESIÓN DIAGNÓSTICA:
Nódulos pulmonares de aspecto indeterminado. Leve derrame pleural bilateral. Corazón aumentado de tamaño. Ateromatosis calcificada aorto-coronaria.